Informe de TC de tórax

Descripción de hallazgos:
Árbol tráqueo-bronquial principal permeable. Grandes vasos mediastínicos de trayecto y calibre normal. En el segmento apical del LSD, se identifica una masa de 77 x 50 mm, que contacta ampliamente con la pleura mediastínica, sin signos categóricos de invasión del mediastino. Amputa el bronquio del segmento apical, sin extensión hacia el bronquio lobar. Nódulo satélite de 14 mm en el mismo lobulo. El parénquima adyacente presenta áreas de atenuación en vidrio esmerilado. Masa de 23 x 42 mm , de bordes bien definidos en el segmento anterior del LSD, con algunos tractos densos hacia la superficie pleural. Presenta algunas calcificaciones nodulares en su espesor e imágenes de corchetes metálicos en la periferia. Engrosamiento pleural en el tercio superior del hemitórax derecho, Bandas densas de aspecto residual en el lobulo superior izquierdo. Nódulos pulmonares bilaterales, no mayores de 5 mm de diámetro, la mayoría calcificados. No se observa linfonodos mediastínicos mayores de 10 mm de diámetro. Enfisema centrolobulillar y paraseptal en ambos lóbulos superiores, con grandes bulas a izquierda.

Impresión diagnóstica:
Masa pulmonar del lóbulo superior derecho de aspecto neoplásico. La segunda masa del lobulo superior derecho con gruesas calcificaciones en su espesor posiblemente corresponder a lesión granulomatosa benigna. Enfisema pulmonar